TC DE TÓRAX
DESCRIPCIÓN DE HALLAZGOS: Árbol traqueo-bronquial principal permeable. Extenso foco de condensación del LII, con densidad heterogénea por zonas con patrón en “empedrado”, lo que puede estar dado por cavitación inicial. Focos de atenuación en vidrio esmerilado bilaterales mutifocales, peribroncovasculares y periféricos. Leve enfisema pulmonar centrolobulillar y paraseptal. Superficies pleurales y pericardio sin alteraciones. Catéter venoso central yugular derecho con extremo en vena cava superior. Corazón de tamaño normal. Grandes vasos mediastínicos de calibre normal. Linfonodos subaórticos de hasta 9 mm. Algunos linfonodos mediastínicos calcificados. Esqueleto torácico sin lesiones.
IMPRESIÓN: Neumonía multifocal, con foco dominante en el LII. Enfisema pulmonar.